Hallazgos: Árbol traqueo-bronquial principal permeable. Pequeños nodulos pulmonares inespecificos en el LSI (imagen 173-100), menores de 5 mm. Trazas de enfisema centrolobulillar, Superficies pleurales y pericardio sin alteraciones. Corazón de tamaño normal. Grandes vasos mediastínicos de trayecto y calibre normales. Pequeña placa calcificada en aorta descendente y arco aórtico. No se observan linfonodos mediastínicos aumentados de tamaño. Esqueleto torácico sin lesiones de aspecto agresivo. Clips quirúrgicos en región mamaria izquierda.
Impresión: Pequeños nodulos pulmonares inespecificos en el LSI.. Trazas de enfisema centrolobulillar. Ateromatosis aortica leve.